HALLAZGOS:
Adecuada opacificación de la arteria pulmonar sus ramas, identificándose un defecto de llenado central en la rama de la arteria pulmonar hacia el segmento anteromedial del lóbulo inferior izquierdo y rama subsegmentaria del LSD, asociados a leve dilatación de los vasos correspondientes. Tronco pulmonar de calibre normal , mide 26 mm de diámetro. Aorta torácica calibre normal, con leve ateromatosis cálcica. Corazón de tamaño normal, con relación VD/VI conservados. Pericardio fino. Bronquios principales permeables.. Atelectasia pasiva completa del lóbulo inferior derecho y casi completa del lóbulo inferior izquierdo. Engrosamiento pleuroparenquimatoso en el segmento apical del lóbulo sural derecho de contorno algo irregular. Otra pequeña imagen de similares características de observa en el segmento posterior del lóbulo superior izquierdo. Cambios post actínicos en la periferia del segmento anterior del lóbulo superior derecho y del lóbulo medio. Extenso derrame pleural bilateral, mayor a derecha. No se observan linfonodos mayores de 10 mm. Disminución de altura del cuerpo vertebral de T12. Gruesa calcificación mamaria derecha de 11 mm Tubo traqueal a 8 mm de la carina. Catéter venoso central derecho y catéter venoso de inserción periférica izquierdo presenta sus extremos en la vena cava superior.

IMPRESIÓN:
Tromboembolismo pulmonar segmentario, de aspecto agudo, sin signos de sobrecarga derecha. Moderado derrame pleural bilateral asociado a atelectasias completo del lóbulo inferior derecho y parcial del lóbulo inferior izquierdo. Opacidades pleuroparenquimatosas en ambos lóbulos superiores, posiblemente cicatriciales. Se sugiere controlar.